Informe de TC de tórax

Hallazgos:
Lesión sólida quística tiroidea derecha, predominantemente quística, con algunos septos y de contornos relativamente bien definidos, que mide aproximadamente 58 x 47 mm en sus diámetros axiales principales x 71 mm de extensión cefalocaudal, alcanzando el mediastino superior. Esta lesión desplaza el esófago y las estructuras vasculares adyacentes y determina significativa disminución del lumen traqueal. Tráquea distal y bronquios principales permeables. Engrosamiento bronquial difuso. Leve retículo subpleural y vidrio esmerilado de predominio en bases pulmonares, asociado a algunas bronquiolectasias por tracción. No se observan panalización. Bandas atelectásicas bilaterales. Discreto engrosamiento subpleural basal izquierdo, que impresiona de origen adherencial. Leve enfisema centrolobulillar y paraseptal. No se observa imágenes de condensación ni nódulos mayores de 3 mm. Pericardio sin alteraciones. No se observa derrame pleural. Corazón de tamaño aumentado. Grandes vasos mediastínicos permeables y de calibre conservados. Placas ateromatosas hipodensas con escasas calcificaciones aórticas. No se observa linfonodos mediastínicos ni axilares aumentados de tamaño. Algunos pequeños linfonodos paraesofágicos. Disminución difusa de la densidad ósea. Esqueleto torácico sin lesiones de aspecto infiltrativo ni destructivas evidentes. Puente óseo entre el sexto y séptimo arco costal posterior izquierdo.

Impresión diagnóstica:
Lesión sólido quística tiroidea derecha con extensión intratorácica, que determina desplazamiento y compresión de estructuras mediastínicas, de naturaleza indeterminada. Se sugiere mejor caracterización con ecografía. Retículo subpleural bibasal, inespecífico. Leve enfisema pulmonar. Ateromatosis aórtica.